Tomografía computada de tórax

Hallazgos:
Árbol tráqueo-bronquial principal permeable. Grandes vasos mediastínicos de trayecto y calibre normal. Defecto de llene compatible con trombo en rama arterial del segmento basal posterior del lóbulo inferior derecho. Pulmones bien insuflados, sin imágenes de condensación. Se observan numerosos nódulos pulmonares (al menos 20), la mayoría en el rango de 5 a 6 mm de diámetro y uno mayor de 15 mm de diámetro en el segmento basal posterior del lóbulo inferior derecho (que medía 10 mm en el reporte previo). . No se observa derrame pleural. No se observa linfonodos mediastínicos mayores de 10 mm en su eje menor. Adenopatía hiliar derecha de centro hipodenso, de 17 mm de diámetro. Corazón de tamaño normal. Relacion VD/VI menor a 1. Calcificación de arterias coronarias. Cambios degenerativos de columna dorsal. Se observa imagen hiperdensa en el espesor de vértebra torácica sin alterar la cortical (sin cambios con respecto a tomografía del año 2011 disponible en archivo de imágenes).

Impresión diagnóstica:
Numerosos nódulos pulmonares en mayor número que los descritos en informe previo. Aumento de tamaño del nódulo del lóbulo inferior derecho. Adenopatia hiliar derecha. Tromboembolía pulmonar segmentaria sin signos de sobrecarga del VD. Ateromatosis coronaria.